Descripción de hallazgos: Árbol traqueo-bronquial principal permeable. No se observa focos de condensación. En el segmento basal posterior del lóbulo inferior izquierdo se observa una opacidad nodular alargada subpleural, de 22 mm. Superficies pleurales y pericárdica sin alteraciones. Corazón de tamaño normal. Grandes vasos mediastínicos de calibre y trayecto normales. Adenopatía subcarinal de 12 mm y paraaórtica de 12 mm. Adenopatía supraclavicular izquierda de 20 mm. Esqueleto torácico sin lesiones traumáticas ni infiltrativas evidentes.
Impresión diagnóstica: Opacidad nodular periférica en la base izquierda que plantea diagnóstico diferencial entre una lesión inflamatoria o neoplásica, se sugiere controlar. Adenopatías mediastínicas y supraclavicular izquierda.